TC de tórax
Hallazgos: Árbol traqueo-bronquial principal permeable. Bronquiectasias cilíndricas y varicosas basales bilaterales, más evidentes en el segmento medial del lóbulo inferior derecho. Disminución de volumen parcial del lóbulo medio, con bronquiectasias en su espesor y banda atelectásica en el segmento medial. Los bronquios centrales se observan permeables. No se observa imágenes de condensación. Bandas atelectásicas subsegmentaria en la lingula. Se observa un nódulo pulmonar sólido de 6 mm ubicado en el segmento basal posterior izquierdo (Imagen 179). Otro nódulo poligonal de 3 mm ubicado en el segmento apical del lóbulo superior derecho (Imagen 42) y otro paracisural izquierdo con aspecto de linfonodos. Nódulo de 3 mm en el segmento apicoposterior del lóbulo superior izquierdo. (Imagen 97). Leve enfisema centrolobulillar y paraseptal, de predominio en lóbulos superiores. Algunas imágenes en vidrio esmerilado de predominio bibasales. Algunas áreas de atrapamiento aéreo en el lóbulo inferior izquierdo. Superficie pleural y pericardio sin alteraciones. Corazón de tamaño normal. Grandes vasos mediastínicos de calibre y trayecto normales. Ateromatosis cálcica de la aorta y de arterias coronarias. No se observa linfonodos mediastínicos ni axilares aumentados de tamaño. Esqueleto torácico sin lesiones traumáticas ni infiltrativas evidentes. Hernias diafragmáticas posteriores bilaterales con contenido adiposo. Quiste renal derecho.
Impresión: Bronquiectasias basales bilaterales. Atelectasia parcial del lóbulo medio. Leve enfisema pulmonar y vidrio esmerilado bibasal inespecífico. Nódulos pulmonares bilaterales de carácter indeterminado que se siguieren controlar.